TC de tórax

Descripción de hallazgos:
Árbol tráqueo-bronquial principal permeable, con algunas calcificaciones parietales en bronquios principales. Grandes vasos mediastínicos de trayecto y calibre normal. Calcificaciones parietales de la aorta ubicadas a nivel del arco y aorta descendente. Pulmones bien insuflados, sin imágenes de condensación. Nódulo ubicado en el segmento basal lateral del LID, mide 13.5 mm. Nódulo calcificado ubicado en el segmento lateral del LII, de 3.5 mm. No se observa derrame pleural. No se observa linfonodos mediastínicos aumentados de tamaño. Corazón de tamaño normal.

Impresión:
Nódulo pulmonar derecho que no es posible precisar si corresponde a un foco secundario o sólo inflamatorio. Se sugiere control precoz en 1 mes. Nódulo calcificado izquierdo, de aspecto benigno. Ateromatosis calcica de la aorta.